Tomografía computada de tórax

Antecedentes clínicos:
Cirugía de revascularización miocárdica. Para cardiorrespiratorio recuperado.

Descripción de hallazgos:
El tubo traqueal se ubica con extremo en el bronquio intermediario. Extensa condensación pulmonar bilateral mayor a izquierda y más denso en las regiones posteriores gravitatorio dependientes. Tubos de drenaje pleural, uno en tercio medio derecho y otro en la base del hemitórax izquierdo. Tubo de drenaje mediastínico. No se observa derrame pleural o neumotórax. Aorta de calibre y trayecto conservado. Arteria pulmonar de calibre normal. No se observan signos de tromboembolismo pulmonar. Vía venosa derecha en vena cava superior. Vía venosa izquierda en tronco venoso braquiocefálico izquierdo y otra vía venosa izquierda en la vena yugular. Corazón con prominencia del VI. Leve cantidad de líquido pericárdico. Catéter ECMO en la aurícula derecha y la aorta ascendente. El catéter auricular se observa sobrepasar el límite de la aurícula, alcanza hasta la vena cava y sobrepasa en 12 mm este límite, podría estar ubicado en una vena hepática. El catéter de la aorta se introduce un 10 mm en el lumen. Aumento de densidad del tejido adiposo del mediastino, líquido laminar postquirúrgico y leve neumomediastino. No se observan colecciones. No se observan adenopatías torácicas. Esófago de grosor conservado con una sonda que alcanza hasta el lumen gástrico. Suturas metálicas esternales sin signos de dehiscencia. Fracturas costales bilaterales.

Impresión:
Intubación monobronquial derecha. Extensas opacidades de relleno alveolar bilaterales. Tubo auricular del ECMO que soprepasa el límite de la vena cava inferior. Cambios quirúrgicos en el mediastino. Leve derrame pericárdico.